Tomografía computada de tórax
Descripción de hallazgos: Árbol tráqueo-bronquial principal permeable. Grandes vasos mediastínicos de trayecto y calibre normal. Nódulo de 5 mm en la periferia del segmento basal anterior del lóbulo inferior derecho, sin cambios respecto a examen anterior. Nódulo de 7 mm. en el segmento anterior del lóbulo inferior derecho, sin cambios. Nódulo subpleural de 4 mm en el segmento basal lateral del lóbulo inferior izquierdo. No han aparecido otros nódulos. Bandas lineales atelectásicas en el lóbulo medio y língula, sin cambios significativos. No se observa derrame pleural. Linfonodos mediastínicos menores a 10 mm. Corazón de tamaño normal. Pequeña hernia hiatal por deslizamiento.
Impresión: Nódulos pulmonares de naturaleza indeterminada, sin cambios al comparar con examen anterior.